TC de tórax
Antecedentes clínicos: Neoplasia testicular operada. Resección de adenopatías mediastínicas.
Descripción de hallazgos: Vía aérea permeable. Parénquima sin focos de condensación o nódulos sospechosos. Pleura normal. Aorta de trayecto y calibre conservado. Arteria pulmonar de calibre normal. Vía venosa en vena cava superior. Clips quirúrgicos en el mediastino. Corazón normal. Linfonodos hiliares y mediastínicos sin alteraciones. Esófago de grosor conservado. Estructura ósea sin lesiones destructivas o infiltrativas.
Impresión diagnóstica: Sin evidencia de diseminación en el tórax.